TC de tórax
Descripción de hallazgos: Árbol tráqueo-bronquial principal permeable. Grandes vasos mediastínicos de trayecto y calibre normal. Pulmones poco insuflados. Focos de condensación bibasales y pequeño foco en el segmento anterior del lóbulo superior, con disminución de volumen, de aspecto atelectásico. Nódulos pulmonares sólidos de 5 mm en los segmentos anterior y apical del LSD. Nódulo pulmonar sólido de 4 mm en el segmento lateral del lóbulo medio. No se observa derrame pleural. No se observa linfonodos mediastínicos aumentados de tamaño. Corazón de tamaño normal. No identifico lesiones óseas traumáticas.
Impresión: Focos de condensación atelectásicas de ambos lóbulos inferiores y lóbulo superior derecho. Nódulos pulmonares sólidos, de naturaleza indeterminada.